Descripción de hallazgos:
Árbol traqueo-bronquial principal permeable. Pulmones sin imágenes de condensación. Moderado componente reticular en ambas lóbulos inferiores que puede estar dado por hipoinsuflación. Se observan pequeñas áreas de vidrio esmerilado en lóbulo medio y lóbulo superior derecho, algunas de ellas peribroncovasculares. Atelectasia parcial de los segmentos basales posterior y lateral del lóbulo inferior derecho, asociado a aumento de atenuación en vidrio esmerilado. Nódulo sólido de 5 mm (imagen 157) y de 6 mm (imagen 187) en el segmento lateral del lóbulo medio. Superficies pleurales y pericardio sin alteraciones. Corazón de tamaño normal. Ateromatosis calcificada coronarias. Grandes vasos mediastínicos de trayecto y calibre normales. No se observan linfonodos mediastínicos mayores a 10 mm. Esqueleto torácico sin lesiones traumáticas ni infiltrativas evidentes.

Impresión diagnóstica:
Opacidades en vidrio esmerilado que pueden estar en contexto inflamatorio-infeccioso. Atelectasia parcial LID. Nódulos pulmonares derechos, inespecíficos. Aterosclerosis coronaria.